TC de tórax

Hallazgos:
Estudio limitado por artefacto de movimiento respiratorio y adquisición en espiración. Árbol tráqueo-bronquial principal permeable. Engrosamiento de las paredes bronquiales asociado a bronquiectasias cilíndricas en los tercios medio y superior de ambos pulmones. Retículo subpleural y engrosamiento septal interlobulillar bilateral, de predominio medio-basal, asociado bronquiectasias y bronquiolectasias por tracción bibasales. No se observa panalización. Derrame pleural laminar bilateral, pericardio sin alteraciones. Corazón de tamaño ha aumentado, crecimiento de aurícula izquierda. Moderada calcificación de arterias coronarias. Grandes vasos mediastínicos de trayecto y calibre normales, calcificación severa del arco aórtico, aorta torácica descendente marcadamente tortuosa. No se observan linfonodos mediastínicos aumentados de tamaño. Múltiples fracturas costales no consolidadas, y desplazadas en la parrilla inferior izquierda. Fracturas por aplastamiento del 11º y 12º cuerpo vertebral dorsal.

Impresión:
Enfermedad pulmonar intersticial con elementos de fibrosis, en estudio con limitaciones técnicas impresiona como patrón de posible UIP. Fracturas costales, fractura flexo compresiva dorsal. Leve derrame pleural bilateral. Cardiomegalia, crecimiento aurícula izquierda. Ateromatosis aortocoronaria.